DESCRIPCIÓN DE HALLAZGOS:
Tráquea y bronquios de calibre normal, permeables. No se identifican áreas de condensación ni nódulos sospechosos. Pequeño nódulo de 2 mm en el segmento lateral del lóbulo medio, posiblemente por impactación mucosa. No hay evidencias de derrame pleural. Corazón de tamaño normal. Arteria pulmonar de calibre conservado. Aorta de calibre y trayecto normales. Múltiples varices periesofágicas. No se identifica adenopatías mediastínicas ni axilares. Hiperplasia de glándula mamaria a derecha. No se identifica lesión ósea destructiva.

IMPRESIÓN:
Varices periesofágicas.